DESCRIPCIÓN DE HALLAZGOS: Vía aérea principal permeable. No se observa focos de condensación ni nódulos pulmonares. Atelectasia en banda lingular. No se identifica derrame pleural. Grandes vasos mediastínicos permeables y de calibre normal. Corazón de tamaño normal. Calcificaciones en arteria coronaria DA. No se observa derrame pericárdico. Tampoco se identificaron adenopatías. Cambios degenerativos en columna vertebral, no se observa lesiones óseas de carácter agresivo.
IMPRESIÓN: Sin evidencia de diseminación secundaria. Ateromatosis coronaria.